Tomografía computada de tórax
Hallazgos: Árbol tráqueo-bronquial principal permeable. No se observa focos de condensación. Nódulo alargado de 7 mm paracisural derecho (imagen 158), sin cambios, con aspecto de linfonodo intrapulmonar. Pequeño nódulo calcificado de 2 mm en el lóbulo superior derecho, benigno, sin cambios. No se observa nódulos pulmonares mayores de 4 mm. Pequeño quiste de aspecto enfisematoso apical derecho, de 9 mm, sin cambios. No se observan focos de condensación. No se observa derrame pleural. Corazón de tamaño normal. Pericardio sin alteraciones. Grandes vasos mediastínicos de trayecto y calibre conservado. Como variante anatómica la arteria vertebral izquierda emerge directamente del cayado aórtico. No observo linfonodos mediastínicos mayores a 10 mm. Secuelas de fracturas costales a izquierda.
Impresión diagnóstica: Sin evidencias de diseminación secundaria.